HALLAZGOS:
Vía aérea central permeable. No se observa focos de condensación. Nódulo en vidrio esmerilado de 8 mm en el segmento apical del lóbulo superior derecho (imagen 86), sin cambios significativos respecto a estudio previo. No han aparecido nuevos nódulos. Superficies pleurales sin alteraciones. Corazón de tamaño normal. No se observa derrame pericárdico. Grandes vasos mediastínicos de trayecto y calibre normales. No se observa adenopatías mediastínicas, hiliares ni axilares. Tampoco hay evidencia de lesiones óseas traumáticas ni destructivas en el esqueleto torácico. Nódulo de Schmorl en el cuerpo vertebral T8. Pequeño quiste hepático en el domo de 5 mm.

IMPRESIÓN DIAGNÓSTICA:
Nódulo en vidrio esmerilado persistente del lóbulo superior derecho, sin cambios.